Tomografía computada de tórax
Hallazgos: Severo derrame pleural derecho , asociado a realce de la pleura y discreto engrosamiento de esta. Con loculaciones a nivel del lobulo superior , donde ademas impresiona haber abscesos intrapulmonares de 3 cm. Disminución de volumen de todo el campo pulmonar derecho. Condensaciones pulmonares derechas en todos sus lóbulos. Pulmón izquierdo bien expandido sin condensaciones. Leve derrame pleural izquierdo. Corazón de tamaño normal. No hay derrame pericárdico. Aorta toraxica y arteria pulmonar , sin alteraciones.
Impresión: Derrame pleural masivo derecho, asociado a realce de la pleura y discreto engrosamiento de esta, con loculaciones a nivel del lobulo superior , donde además impresiona haber abscesos intrapulmonares . Condensaciones pulmonares derechas. Mínimo derrame pleural izquierdo.